TC de tórax

Hallazgos:
Árbol tráqueo-bronquial principal permeable. Nódulo en el segmento superior del lóbulo inferior izquierdo, sin cambios respecto a estudio previo, mide 14 mm. Persiste patrón micronodular difuso, sin cambios. No observo nódulos nuevos. Se observa reticulado fino periférico en la zona anterior del hemitórax izquierdo, de similar magnitud que en examen previo. No se observa derrame pleural. Grandes vasos de calibre y trayecto conservados. Placas ateromatosas aórticas. Corazón de tamaño normal. No se observa derrame pericárdico. Adenopatía paratraqueal derecha de similar magnitud que en estudio previo, mide 12 mm. Hernia hiatal por deslizamiento. Persiste lesiones óseas sin cambios respecto de estudio previo.

Impresión diagnóstica:
Estabilidad en las lesiones pulmonares respecto de estudio previo en relación a neoplasia pulmonar conocida. Lesiones óseas sin cambios significativos. Ateromatosis aórtica.